TOMOGRAFÍA COMPUTADA DE TÓRAX
HALLAZGOS: Árbol tráqueo-bronquial principal permeable. En la región central del lóbulo inferior derecho se observa un área con densidad de partes blandas, que impresiona extenderse al mediastino adyacente, no delimitable en este estudio no contrastado. Atelectasia parcial de lóbulo medio y del lóbulo inferior derecho asociadas a opacidades de relleno alveolar. Derrame pleural derecho de leve cuantía. Bandas atelectásicas en el lóbulo inferior izquierdo. Adenopatía subcarinal de 15 mm en el eje menor. Algunos linfonodos mediastínicos calcificados. Grandes vasos mediastínicos de trayecto y calibre normal. Corazón de tamaño normal. Stent coronario. No se observa lesiones óseas traumáticas o destructivas en esqueleto toráxico
IMPRESIÓN DIAGNÓSTICA: Focos de relleno alveolar y atelectasia de lóbulo medio y lóbulo inferior derecho. Posible masa pulmonar del LID. Correlacionar con exámenes previos. De estimarse necesario, se sugiere realizar estudio contrastado. Derrame pleural izquierdo leve. Adenopatía subcarinal, inespecífica.